TC de tórax

Descripción de hallazgos:
Traquea y bronquios principales permeables. Engrosamiento de las paredes bronquiales en forma difusa y algunos bronquios segmentarios y subsegmentarios en lóbulo superior e inferior izquierdo, con ocupación por secreciones. Algunas bronquiectasias cilíndricas bilaterales, mayores en el lóbulo medio Se observan opacidades nodulares centrolobulillares, algunas con morfología en árbol en brote bilaterales en forma difusa, sin cambios significativos respecto a estudio previo, sin embargo, hay algunas confluentes en el segmento superior del lóbulo inferior derecho. No se observa focos de condensación ni nódulos sospechosos. Derrame pleural laminar bilateral, mayor a izquierda. Corazón de tamaño normal. Pericardio sin lesiones. Grandes vasos mediastínicos de trayecto y calibre normal. Placa ateromatosas calcificadas aórticas y de vasos supraaórticos. No se observan linfonodos mediastínicos aumentados de tamaño. Nódulo hipodenso tiroideo derecho de 9 mm. Pequeña hernia hiatal por deslizamiento.

Impresión diagnóstica:
Enfermedad difusa de la vía aérea, con bronquiectasias y signos inflamatorios bronquiales, sin variaciones significativas. Derrame pleural laminar bilateral. Ateromatosis aórtica.